Tomografía computada de tórax
Descripción de hallazgos: Se obtiene contraste adecuado de la arteria pulmonar y sus ramas. Tronco de la arteria pulmonar dilatado (3,2 cm). Defectos de llene parcialmente oclusivos en arterias pulmonares centrales y segmentarias de ambos pulmones Relacion VD/VI de 1,4. No se observa focos de condensación. Arbol traqueobronquial permeable. No se observa derrame pleural